TOMOGRAFÍA COMPUTADA DE TÓRAX
DESCRIPCIÓN DE HALLAZGOS: Tráquea y bronquios principales permeables. Foco de condensación en ambos lóbulos inferiores, compatible con diagnóstico clínico. Diminución de tamaño significativa de las adenopatías cervicales, mediastínicas, hiliares y axilares. Estas últimas han experimentado necrosis central. Corazón de tamaño normal. Diminución del derrame pericárdico. No se observa derrame pleural.